TC de tórax
Hallazgos: Vía aérea principal permeable. No se observa focos de condensación. Persiste nódulo sólido del segmento superior del lóbulo inferior derecho de 4 mm paracisural, sin variaciones respecto a examen previo. No han aparecido otros nódulos pulmonares. No se observa derrame pleural. Grandes vasos mediastínicos permeables y de calibre normal. Placas de ateroma parcialmente calcificadas aórticas. Corazón de tamaño normal, sin derrame pericárdico. Calcificaciones en arterias coronarias. No se observa adenopatías mediastínicas. Nódulo tiroideo izquierdo con densidad líquida de 30 mm. Acuñamiento de cuerpo vertebral T7, ya descrito previamente.
Impresión diagnóstica: Nódulo pulmonar del lóbulo inferior derecho sin cambios. Resto del examen sin variaciones significativas.